INFORME DE TC DE TÓRAX

HALLAZGOS:
Árbol traqueo bronquial principal permeable, con secreciones en tráquea y engrosamiento bronquial bilateral. Nódulo pulmonar poligonal pericisural en segmento superior del lóbulo inferior derecho de 8 mm (imagen 150), puede corresponder a linfonodo intrapulmonar, al igual que en la opacidad nodular adosada a la cisura izquierda (imagen 158).. No se observa focos de condensación ni nódulos sospechosos. No identifico derrame pleural ni pericárdico. Grandes vasos mediastínicos de trayecto y calibre normal. Placas ateromatosas hipodensas aórticas, con algunas calcificaciones. Troncos vasculares supraaórticos permeables, con escasas placas ateromatosas mixtas. Corazón de tamaño normal. No se observan linfonodos mediastínicos aumentados de tamaño. Fracturas consolidadas desde el 6º al 9º arcos costales derechos, que se correlacionan con imagen pseudonodular en radiografía de tórax. Cambios degenerativos en columna dorsal. No se observan lesiones óseas de aspecto agresivo. Pequeña hernia hiatal. Cálculo calcificado intravesicular.

IMPRESIÓN:
Algunos signos inflamatorios de la vía aérea. Ateromatosis aórtica y de vasos supraaórticos. Pequeña hernia hiatal. Colecistolitiasis.